Hallazgos: Árbol traqueo-bronquial principal permeable. Bronquiectasia quística aislada en el segmento basal lateral del lóbulo inferior izquierdo. No se observan imágenes de condensación ni nódulos mayores de 4 mm. Superficies pleurales y pericardio sin alteraciones. Corazón de tamaño normal. Grandes vasos mediastínicos de trayecto y calibre normales. Calcificaciones parietales aórticas y en troncos supraaórticos. No se observa linfonodos mediastínicos aumentados de tamaño. Esqueleto torácico sin lesiones traumáticas ni infiltrativas evidentes. Hernia hiatal por deslizamiento.
Impresión: Examen sin evidencias de diseminación secundaria. Ateromatosis aórtica y de troncos supraaórticos. Pequeña hernia hiatal.